TOMOGRAFÍA COMPUTADA DE TÓRAX

DESCRIPCIÓN DE HALLAZGOS:
Árbol traqueo-bronquial permeable. Engrosamiento bronquial e impactaciones mucosas en la vía aérea periférica, con algunas dilataciones bronquiolares, especialmente en el lóbulo medio. Pulmones adecuadamente insuflados. No se observa condensación. Nódulos sólidos de 10 mm en el segmento medial del lóbulo medio, de 6 mm en el segmento lateral lóbulo medio y de 7 mm en el segmento basal lateral del LII (Imagenes 168, 190, 194), que no han cambiado significativamente. Pequeños nodulillos centrolobulillares en los lóbulos superiores no mayores a 3 mm. Tenue patrón de atenuación en mosaico pulmonar bilateral, más acentuado lóbulos superiores. Superficie pleural y pericardio sin alteraciones. Corazón de tamaño normal. Grandes vasos mediastínicos de calibre y trayecto normal. No se observan linfonodos mediastínicos aumentados de tamaño. Esqueleto óseo sin alteraciones traumáticas ni infiltrativas.

IMPRESIÓN:
Nódulos sólidos bilaterales sin cambios significativos respecto a examen previo. Algunos signos tomográficos de bronquiolitis constrictiva.